INFORME DE TC DE TÓRAX
DESCRIPCIÓN DE HALLAZGOS: Árbol traqueo bronquial- principal permeable. No se observa imágenes de condensación. Nódulos pulmonares de 4 mm en segmento posterior del lóbulo superior derecho y lateral del lóbulo medio (imagen 77 y 153). Otro nódulo en el lóbulo medio. Nódulos pulmonares de 5 mm en segmento basal lateral del lóbulo inferior izquierdo (imagen 244 y 250), segmento superior del lóbulo inferior izquierdo (imagen 176) y de 5 mm en segmento basal lateral del lóbulo inferior derecho (imagen 224). Nódulos subsólidos de 6 y 4 mm (imagen 164) en segmento superior del lóbulo inferior derecho. Nódulo calcificado de 7 mm en segmento apical del lóbulo inferior derecho, benigno. Leve enfisema centrolobulillar bilateral. Superficies pleurales y pericardio sin alteraciones. Corazón de tamaño normal. Grandes vasos mediastínicos de trayecto y calibre normal. Placas de ateroma hipodensas en aorta descendente. No se observa linfonodos mediastínicos aumentados de tamaño. Esqueleto torácico sin lesiones traumáticas ni destructivas. Nódulos tiroideos calcificados izquierdos de 5 y 7 mm.
IMPRESIÓN: Pequeños nódulos pulmonares bilaterales, de naturaleza indeterminada. Leve enfisema pulmonar. Nódulos tiroideos izquierdos. Ateromatosis aórtica.